TC de tórax
Hallazgos: Árbol traqueo bronquial principal permeable. Parénquima pulmonar sin imágenes de condensación. Focos de atenuación en mosaico pulmonares, con atrapamiento aéreo en cortes espirativos de distribución parchada bilateral, levemente mayor hacia las bases. Pequeño nódulo en la cisura mayor derecha de 3 mm. Corazón de tamaño normal. No se observa derrame pericárdico. Grandes vasos mediastínicos son de trayecto y calibre normales. Ateromatosis calcificada de aorta. Linfonodos paratraqueales inferiores bilaterales, hiliares bilaterales, subcarinales, paraórticos, retrocrurales y subaórticos, algunos de ellos aumentados de tamaño hasta 11 mm. No se observa derrame pleural. Esqueleto torácico sin lesiones destructivas.
Impresión: Adenopatía hiliares y mediastínicas, inespecíficas. Hallazgos sugerentes de obstrucción de la vía aérea pequeña. Pequeño nódulo cisural derecho, de aspecto indeterminado. Ateromatosis aórtica.